TC de tórax

Descripción de hallazgos:
Examen técnicamente adecuado, con buena opacificación de la arteria pulmonar y sus ramas principales. No se observan defectos de llene categóricos en el árbol arterial pulmonar compatibles con trombos. Dudoso defecto de llene en el segmento para lóbulo medio, que impresiona artefactual. Tronco de la arteria pulmonar de 22 mm de diámetro. Cámaras cardiacas de tamaño conservado, con relación VD/VI menor a 1. Superficie pericárdica sin alteraciones. Grandes vasos mediastínicos de calibre conservados. No se observan linfonodos mediastínicos ni axilares aumentados de tamaño. No se observa derrame pleural. Árbol traqueo-bronquial principal permeable. Pulmones adecuadamente insuflados, sin imágenes de condensación ni nódulos sospechosos mayores de 6 mm. En el esqueleto torácico no se observan lesiones óseas destructivas.

Impresión:
Examen sin evidencias de tromboembolismo pulmonar.